Informe de TC de tórax
Descripción de hallazgos: Árbol tráqueo-bronquial principal permeable. Pulmones bien insuflados, sin sombras de condensación. Nódulo pulmonar paracisural de 4 mm en segmento medial del lobulo medio derecho. Opacidad focal de 9 mm con densidad en vidrio esmerilado en segmento superior del lobulo inferior izquierdo. No se observa derrame pleural. No se observa linfonodos mediastínicos mayores de 10 mm. Corazón de tamaño normal. Grandes vasos mediastínicos de trayecto y calibre normal. No se observan lesiones óseas destructivas en el segmento evaluado.
Impresión: Pequeño nódulo pulmonar paracisural en el lobulo medio, de aspecto benigno. Opacidad focal de naturaleza indeterminada en el lobulo inferior izquierdo. Resto del examen sin hallazgos de significado patológico.